TC DE TÓRAX

DESCRIPCIÓN DE HALLAZGOS:
Tráquea y bronquios permeables, de calibre normal. Opacidad de relleno alveolar y en vidrio esmerilado de distribución central bilateral, asimétrico, de menor cuantía al correlacionar con radiografías previas. Engrosamiento bronquial bilateral y de septos inter lobulillares visibles en las regiones inferiores. Discreto derrame pleural bilateral. Grandes vasos de trayecto normal. La aorta ascendente mide 38 mm y la aorta descendente 32 mm. El tronco de la arteria pulmonar principal mide 33 mm. Corazón aumentado de tamaño. Linfonodos mediastínicos levemente aumentados de tamaño. Vía venosa con extremo en vena cava superior.

IMPRESIÓN DIAGNÓSTICA:
Hallazgos compatibles con edema pulmonar. Cardiomegalia. Aumento de calibre del tronco de la arteria pulmonar.